TC de tórax
Descripción de hallazgos: Vía aérea principal permeable, con algunas secreciones en el lumen de la tráquea. Derrame pleural moderado a derecha y leve a izquierda, asociado atelectasia parcial de los lóbulos inferiores. Algunas opacidades en vidrio esmerilado de distribución en parche en ambos campos pulmonares, principalmente en los lóbulos inferiores y de predominio peribroncovascular. No se observa nódulos pulmonares sospechosos. No se observa neumotórax. Grandes vasos del mediastino de calibre conservado, con extensas calcificaciones parietales aórticas y en troncos supraaórticos. Corazón de tamaño normal. No se observa derrame pericárdico. Calcificaciones coronarias. Linfonodos mediastínicos de tamaño normal. No se visualiza el lóbulo tiroideo D izquierdo. Derecho es de tamaño aumentado. Aumento de densidad de las partes blandas de las regiones supraclavicular y axilar derechas, sin colecciones delimitadas. Nódulo con densidad de liquido bien delimitado en el plano adiposo subcutáneo superficial de la región dorsolateral derecha de 34 mm. Secuelas de fractura del cuerpo esternal.
Impresión: Derrame pleural bilateral mayor a derecha asociado a atelectasias de los lóbulos inferiores. Opacidades en vidrio esmerilado bilaterales, que pueden ser de origen inflamatorio. Aumento de densidad de las partes blandas supraclaviculares y axilares derechas, posiblemente por hematoma en evolución. Ateromatosis aortocoronaria. Nódulo subcutáneo dorsal derecho, de aspecto quístico.